Informe de TC de tórax

Hallazgos:
Árbol traqueo-bronquial principal permeable. Algunas secreciones mucosas adheridas a la pared de la tráquea. Engrosamiento difuso de las paredes bronquiales. Pulmones sin imágenes de condensación. Densidades lineales residuales en el segmento apical del lóbulo superior derecho. Pequeño nódulo calcificado de 4 mm en la periferia del segmento superior del LID (Imagen 214), benigno. Nódulo sólido de 7 mm en el lóbulo medio (Imagen 284). Trazas de enfisema, de predominio paraseptal, y quistes pulmonares aislados de pared fina Superficies pleurales y pericardio sin alteraciones. Corazón de tamaño normal. Dilatación de aorta ascendente, mide 51 mm. Ateromatosis aortocoronaria. No se observa linfonodos mediastínicos aumentados de tamaño. Lesión lítica del sexto arco costal posterior, con importante componente de partes blandas, que mide 65 x 43 x 68 mm y se extiende al plano graso adyacente, aparentemente sin compromiso de los planos musculares en este estudio sin contraste. En el cuerpo de T9, se observa una lesión lítica de 13 mm.

Impresión:
Lesión lítica del sexto arco costal posterior, con importante componente de partes blandas, que probablemente corresponde a implante secundario. Lesión lítica vertebral dorsal, de naturaleza indeterminada. Nódulo pulmonar del lóbulo medio de aspecto indeterminado. Dilatación de aorta ascendente. Ateromatosis aortocoronaria.